TC de tórax

Hallazgos:
Árbol traqueo bronquial principal permeable. Estructura vasculares mediastínicas sin alteraciones. No se observa linfonodos mediastínicos aumentados de tamaño. Cámaras cardiacas de tamaño normal. No se observa derrame pleural. No se observa derrame pericárdico. Pequeña formación quística de pared fina y contenido aéreo en el segmento lateral del lóbulo medio de aproximadamente 1.7 cm. Nódulo de 3.5 mm de diámetro en el segmento anterior del lóbulo superior derecho, en situación paracisural. Discreto aumento de tamaño de la glándula tiroidea.